Informe de TC de tórax

Antecedentes clínicos de hipertensión arterial. Observación coartación aórtica o renovascular. Hallazgos. Aorta de calibre y trayecto normales, con placas de ateroma mixtas en el cayado. No se identifican imágenes de coartación aórtica. No hay evidencias de hematoma murales ni flap de disección. Las medidas son Anillo aórtico 21 x 27 mm. Raíz aórtica 32 x 32 x 33 mm. Aorta ascendente 29 x 29 mm. Aorta ascendente distal 31 mm. Arco aórtico 24 mm. Itsmo 23 mm. Aorta descendente proximal 26 mm. Aorta descendente supradiafragmática 24 mm. Corazón con hipertrofia ventricular izquierda, con espesores de pared medido en 3 cámaras de 14 mm la pared septal y 10 mm la pared posterolateral. Algunas placas calcificadas en arterias coronarias. Tronco vasculares supraaórticos de calibre normal. Arteria pulmonar de 26 mm. Moderado enfisema pulmonar centrolobulillar y paraseptal de predominio en ambos lóbulos superiores. Nódulo de 4 mm en segmento basal lateral del lóbulo inferior derecho (imagen 226). Linfonodos intrapulmonares en lóbulo medio y língula. Engrosamiento casquetes pleurales apicales bilateral. Banda atelectásica subsegmentaria en ambos lóbulos inferiores, língula y lóbulo medio. No hay evidencias de derrame pleural. No se identifican adenopatías en mediastino.

Impresión:
Ateromatosis aortocoronaria. Hipertrofia ventricular izquierda. Moderado enfisema pulmonar.